INFORME DE TC DE TÓRAX

DESCRIPCIÓN DE HALLAZGOS:
Vía aérea central permeable. No se observa focos de condensación ni nódulos sospechosos. Pequeños nódulos sólidos de hasta 4 mm en el segmento apical del LSD (imagen 54) en el segmento apicoposterior de LSI (imagen 88), en el segmento superior del LII (imagen 166) y en el segmento inferior de la língula (imagen 187). Nódulos sólidos subpleurales poligonales de 5 mm, dos en el segmento anterior de LSD (imágenes 131), uno en el segmento lateral del LM (imagen 187), de otro en el segmento basal lateral del LII (imagen 241), con características de linfonodos intrapulmonares. Superficies pleurales sin alteraciones. Corazón de tamaño normal. No se observa derrame pericárdico. Grandes vasos mediastínicos de trayecto calibre normales. No se observan adenopatías mediastínicas. Tampoco se identifican lesiones óseas infiltrativas. Espondilosis dorsal baja. Lesión focal hipodensa esplénica de bordes bien delimitados, que mide 23 mm.

IMPRESIÓN:
Lesión focal esplénica de naturaleza indeterminada.